TC de tórax
Hallazgos: Tráquea y bronquios principales permeables. No observo nódulos ni masas pulmonares. Quiste de 5 mm en el lóbulo superior izquierdo. En el mediastino no observo adenopatías. Aorta y arteria pulmonar de calibre y trayecto normal. Esófago torácico de características normales. El corazón es de tamaño normal, no hay alteraciones en el pericardio.
Impresión: Sin evidencias de extensión intratorácica de su enfermedad de base.